Informe de TC de tórax

Hallazgos:
Árbol tráqueo-bronquial principal permeable. Grandes vasos mediastínicos de trayecto y calibre normal. Tronco de la arteria pulmonar de 24 mm. Defectos de llene compatibles con trombos en ramas segmentarias del lóbulo superior e inferior derecho. Corazón de tamaño normal, relación VD/VI menor a 1. Pulmones bien insuflados, sin imágenes de condensación. Escaso enfisema paraseptal. En ambos pulmones se observa algunos nódulos pulmonares sólidos (al menos 7), el mayor de ellos de 6 mm en el lóbulo superior derecho. No se observa derrame pleural. No se observa linfonodos mediastínicos aumentados de tamaño.

Impresión:
Tromboembolia pulmonar, sin signos de sobrecarga del VD. Pequeños nódulos pulmonares sólidos de naturaleza indeterminada. Enfisema pulmonar leve